INFORME DE TC DE TÓRAX

HALLAZGOS:
Adquisición limitada por artefacto de movimiento y barrido en espiración. Vía aérea principal permeable. Tubo traqueal en posición baja, a 14 mm de la carina. Atelectasia completa de los lóbulos inferiores. No se identifica nódulos sospechosos y focos de condensación. Derrame pleural laminar derecho. Grandes vasos mediastínicos permeables y de calibre conservado. Corazón de tamaño normal, no se observa derrame pericárdico. Linfonodos mediastínicos de hasta 10 mm. Sonda enteral avanzada a abdomen y catéter yugular izquierdo con extremo distal en vena innominada. Esqueleto torácico sin lesiones destructivas ni traumáticas.

IMPRESIÓN DIAGNÓSTICA:
Atelectasia de lóbulos inferiores.